Informe de TC de tórax

Descripción de hallazgos:
Examen técnicamente adecuado, con buena opacificación de la arteria pulmonar y sus ramas. No se observan defectos de llene en el árbol arterial pulmonar compatibles con trombos. Tronco de la arteria pulmonar de 22 mm de diámetro. Cámaras cardiacas de tamaño conservado, con relación VD/VI < 1. Grandes vasos mediastínicos sin alteraciones. Ateromatosis calcificada aortica y supraaortica. No se observan linfonodos mediastínicos aumentados de tamaño. Pequeña calcificación axilar derecha. Moderado derrame pleural derecho, sin signos de tabicación. Catéter de drenaje en la región basal del hemitórax derecho. Pericardio sin alteraciones. Árbol traqueo-bronquial principal permeable. Opacidades parcheadas en vidrio esmerilado, de distribución difusa y centrolobulillar en pulmón izquierdo, asociados a engrosamiento septal interlobulillar irregular de predominio en LII. Nódulo pulmonar subsólido en segmento lingular de 8 mm (imagen 190). Esqueleto torácico sin lesiones traumáticas ni infiltrativas evidentes.

Impresión:
Examen sin evidencias de tromboembolismo pulmonar. Opacidades en vidrio esmerilado asociado a engrosamiento septal izquierdo que pueden estar en contexto inflamatorio y eventualmente una hemorragia pulmonar. Leve a moderado derrame pleural derecho. Ateromatosis aortica y de vasos supraaorticos.